Tomografía computada de tórax

Hallazgos:
Grandes vasos mediastínicos de calibre normal. Ateromatosis aórtica. Extensa enfermedad ateromatosa de arterias coronarias. Cambios de cirugía de revascularización miocárdica con puente aorto-coronario a la ADA distal, que

Impresión:
Aparentemente hay otro puente entre el segmento proximal de la arteria circunfleja y el extremo distal de una rama OM, permeable en sus segmentos proximal y medio, no se identifica contraste hacia distal. Corazón aumentado de tamaño por dilatación del VI, con adelgazamiento y reemplazo adiposo subendocárdico septo - apical, compatible con secuela infarto. Resto sin cambios.